Tomografía computada de tórax

Hallazgos:
Árbol traqueo-bronquial principal permeable. No se observa nódulos pulmonares ni focos de condensación. Engrosamiento pleuroparenquimatoso periférico del lóbulo superior izquierdo con un discreto retículo, sugerente de cambios actínicos. Quiste aéreo de 20 mm en segmento lateral del lóbulo medio, de leve mayor tamaño. Bandas atelectásicas basales a derecha. Superficies pleurales pericardio sin alteraciones. Corazón de tamaño normal. Grandes vasos mediastínicos de calibre conservado. Placa calcificada en arco y aorta descendente. No se observan linfonodos mediastínicos, hiliares ni axilares mayores a 10mm. Lesiones escleróticas en la porción superior del cuerpo vertebral de T12. Foco de enostosis de cabeza humeral izquierda sin cambios desde el 2011. Glándula tiroides atrófica con nódulo hipodenso a derecha. Signos de mastectomía parcial izquierda, pequeña calcificación mamaria izquierda de 3 mm. Lesión de estirpe lipomatosa bajo el músculo recto abdominal derecho en el tercio superior, de aproximadamente 22 mm de diámetro transverso. Lesiones hipodensas en lóbulo hepático derecho de 10 y 18 mm (esta última media 141 mm).

Impresión:
Lesión esclerótica de T12, de naturaleza indeterminada. Nódulo tiroideo derecho. Ateromatosis cálcica aórtica. Lesiones hepáticas hipodensas, una de ellas de mayor tamaño.